TC de tórax
Hallazgos: Árbol traqueo-bronquial principal permeable. Pulmones sin imágenes de condensación ni nódulos sospechosos. Superficies pleurales sin alteraciones. Corazón de tamaño normal. Leve derrame pericárdico. Grandes vasos mediastínicos de trayecto y calibre normales. El tronco de la arteria pulmonar es de calibre normal, mide 20 mm. No se observa linfonodos mediastínicos aumentados de tamaño. No se observan lesiones óseas agresivas.
Impresión diagnóstica: Leve derrame pericárdico.